Informe de TC de tórax
Hallazgos: Árbol tráqueo bronquial principal permeable, con engrosamiento bronquial difuso asociado a bronquiectasias cilíndricas en el pulmón izquierdo de predominio en lóbulo superior. Signos de impactacion mucosa en la lingula y en el segmento lateral del lóbulo inferior izquierdo, con tenues densidades centrolobulillares y en el esmerilado peribronquiolares. No se observa focos de condensación ni nódulos pulmonares mayores a 4 mm. Tenue disminución de densidad del parénquima pulmonar izquierdo, con menor número de estructuras vasculares. Superficies pleurales y pericardio sin alteraciones. Corazón de tamaño normal. Calcificaciones coronarias. Grandes vasos mediastínicos de calibre y trayecto habituales. Aorta con calcificaciones parietales. Adenopatías prevertebrales y retrocrurales de hasta 12 mm. No se observan lesiones óseas destructivas. Gran hernia hiatal que contiene fondo y cuerpo gástricos ha ascendido al tórax..
Impresión diagnóstica: Bronquiectasias de predominio en lóbulo superior, algunos signos inflamatorios bronquiales y de bronquiolitis constrictiva a izquierda. Adenopatías retrocrurales y prevertebrales. Gran hernia hiatal. Ateromatosis aortocoronaria.